Tomografía computada de tórax

Hallazgos:
Vía aérea principal permeable. Cisura accesoria como variante anatómica en el lóbulo superior derecho. No se observa focos de condensación. Dos pequeños nódulos pulmonares de 3 mm en los segmentos basal lateral del lóbulo inferior izquierdo (262) y en el segmento medial del lóbulo medio (180, ambos serie 6). Vidrio esmerilado periférico en los lóbulos inferiores y lóbulo medio, asociado a leve engrosamiento septal interlobulillar y algunas bandas parenquimatosas, sin bronquiectasias por tracción ni panalización. No se observa derrame pleural. Grandes vasos del mediastino permeables y de calibre conservado. Placas de ateroma parcialmente calcificadas parietales aórticas. Corazón de tamaño normal. Calcificaciones en arterias coronarias. Leve cantidad de líquido pericárdico. No se identificaron adenopatías mediastínicas según criterio de tamaño. Aumento de tamaño del lóbulo tiroideo derecho , presenta un nódulo con áreas quísticas y calcificaciones. Calcificación puntiforme mamaria derecha. Sin lesiones óseas de carácter agresivo.

Impresión:
Muy pequeños nódulos pulmonares bilaterales de naturaleza indeterminada.. Enfermedad pulmonar difusa con patrón indeterminado para neumonía intersticial usual. Ateromatosis aortocoronaria. Bocio y nódulo tiroideo derecho.